HALLAZGOS: Tubo traqueal de traqueostomía a 55 mm de la carina. Disminución de los focos de relleno alveolar y vidrio esmerilado así como las lesiones cavitadas periféricas del lóbulo superior derecho. Ha aparecido una opacidad alveolar alargada en el segmento apicoposterior de lóbulo superior izquierdo de 13 mm. Bronquiectasias en el lóbulo superior derecho y opacidades nodulares e imágenes de aspecto quístico, sin cambios. Tubo de drenaje izquierdo sin cambios de posición. Hidroneumotórax a derecha, sin cambios significativos, con componente intracisural. Hidroneumotórax izquierdo, con discreto aumento del neumotórax. El neumomediastino ha disminuido y persiste el aumento de atenuación del tejido adiposo. La colección mediastínica anterior derecha y las colecciones periesofágicas de leve menor tamaño que en estudio previo; la colección anterior tiene un componente extrapleural basal anterior que ha variado significativamente, así como tampoco el componente extrapleural de la colección posterior derecha. Persiste colección en relación a la aorta descendente que se extiende hasta la crura diafragmática, de 10 mm de grosor, sin cambios significativos. Tubos de drenaje derechos con extremos distales en mediastino anterior (paraesternal superior) y paraesofágico derecho, sin cambios de posición. Corazón de tamaño normal. No se observa derrame pericárdico. Linfonodos mediastínicos de hasta 10 mm paratraqueales bilaterales, sin cambios. Catéter venoso central subclavio izquierdo con extremo distal en vena braquiocéfalica izquierda y pequeño trombo periférico en la confluencia venosa braquiocefálica. Enfisema de partes blandas de la pared torácica a derecha y cervical de menor cuantía. Esqueleto torácico sin lesiones traumáticas ni infiltrativas evidentes. Sonda enteral avanzada al estomago.
IMPRESIÓN: Control de mediastinitis. Leve disminución de las colecciones mediastínicas anterior derecha y periesofágica. Estabilidad de tamaño de las colecciones extrapleural derechas. Disminución del compromiso parenquimatoso visible en estudio previo. Aparición de pequeño foco de relleno alveolar en el lóbulo superior izquierdo. Hidroneumotórax bilateral. Pequeño trombo marginal en la confluencia venosa braquiocefálica. Resto sin variaciones significativas.